Informe de TC de tórax

Descripción de hallazgos:
Examen con adecuada opacificación de la arteria pulmonar y sus ramas segmentarias, limitado por artefactos de movimiento. En estas condiciones: No se observan defectos de llene en el árbol arterial principal ni segmentario pulmonar compatibles con trombos. Tronco de la arteria pulmonar de 25 mm de diámetro. Cámaras cardiacas de tamaño conservado, con relación VD/VI < 1. Grandes vasos mediastínicos sin alteraciones. No se observan linfonodos mediastínicos aumentados de tamaño. Derrame pleural bilateral de leve cuantía. Catéter de drenaje percutáneo derecho con extremo distal en cisura menor. Pericardio sin alteraciones evidentes. Vía aérea principal permeable. Tubo traqueal a 43 mm de la carina. Ha aumentado el compromiso parenquimatoso respecto a examen previo, observándose una extensa condensación que compromete el lóbulo inferior derecho en su totalidad, el segmento posterior del lóbulo superior derecho y los segmentos basales posterior y lateral del lóbulo inferior izquierdo. Han aumentado también las opacidades en vidrio esmerilado de distribución parcheada en lóbulos superiores y medio. Catéter central derecho con extremo distal en vena innominada. Sonda enteral avanzada a abdomen. Esqueleto torácico sin lesiones destructivas.

Impresión:
Examen sin evidencias de tromboembolismo pulmonar actual en árbol arterial pulmonar principal ni segmentario. Mayor compromiso parenquimatoso caracterizado por extensa condensación en lóbulo inferior derecho y segmentarias en lóbulo superior derecho y basal izquierda, con aumento del infiltrado en vidrio esmerilado bilateral. Derrame pleural bilateral de leve cuantía.